TC de tórax
Hallazgos: Árbol traqueo-bronquial principal permeable. Pulmones sin imágenes de condensación ni nódulos sospechosos. Pequeña opacidad peribronquiolar en el segmento anterior del lóbulo superior izquierdo (imagen 88), inespecífica. Superficies pleurales y pericardio sin alteraciones. Corazón de tamaño normal. Grandes vasos mediastínicos de trayecto y calibre normales. No se aprecia nódulos o masas mediastínicas por este método. No se observa linfonodos mediastínicos aumentados de tamaño. Esqueleto torácico sin lesiones.
Impresión: Examen sin hallazgos de significado patológico específico.